Descripción de hallazgos: Árbol traqueo-bronquial principal permeable. Pulmones adecuadamente insuflados, sin imágenes de condensación. Superficies pleurales y pericardio sin alteraciones. Corazón de tamaño normal. No se observan linfonodos mediastínicos ni hiliares mayores de 10 mm. Como variante anatómica se observa prolongación del receso pericárdico superior hacia el espacio paratraqueal superior derecho. Pequeños nodulos de 2 mm en el segmento superior del LID (imagen 112 ) y lóbulo medio (imagen 133). Esqueleto torácico sin lesiones traumáticas ni destructivas.
Impresión: Pequeños nódulos de naturaleza indeterminada.